Informe de TC de tórax

Descripción de hallazgos:
Árbol traqueo-bronquial principal permeable. Incidentalmente se observa defecto de llene en rama segmentaria basal posterior de la arteria pulmonar en el lóbulo inferior izquierdo, compatible con trombo endoluminal. Tronco de la arteria pulmonar de 20 mm de diámetro. Cámaras cardiacas de tamaño conservado, con relación VD/VI < 1. No se observan imágenes de condensación ni nódulos sospechosos. Pequeño nódulo poligonal en el lóbulo inferior derecho de 7 mm, que muy posiblemente corresponde a un linfonodo. No se observa derrame pleural. Pericardio sin alteraciones. Corazón de tamaño normal. Grandes vasos mediastínicos de trayecto y calibre normales. No se observan linfonodos mediastínicos aumentados de tamaño. Pequeño nódulo ístmico tiroideo hipodenso. Esqueleto torácico sin lesiones.

Impresión diagnóstica:
Tromboembolismo pulmonar segmentario basal izquierdo, sin signos de sobrecarga derecha. Pequeño nódulo tiroideo.